Hallazgos: Árbol tráqueo-bronquial principal permeable. Grandes vasos mediastínicos de trayecto y calibre normal. Ateromatosis cálcica del cayado aórtico. Pulmones bien insuflados, sin imágenes de condensación ni nódulos. Atelectasia plana basal derecha. Finas atelectasias de ambos lóbulos superiores. No se observa derrame pleural. No se observa linfonodos mediastínicos aumentados de tamaño. Dilstensión esofágica con gas y sonda en su interior. Corazón de tamaño normal. Importantes cambios degenerativos en columna dorsal. En cortes abdominales se ve neumoperitoneo.